TC de tórax
Descripción de hallazgos: Árbol traqueo bronquial principal permeable. Nódulo de 4 mm en el límite entre segmento anterior y posterior del lóbulo superior derecho. Nódulo de 9 mm en el segmento medial del lóbulo medio. Adenopatía yugular inferior izquierda, cercana al tronco venoso izquierdo, de 2,7 cm de diámetro. Adenopatía para traqueal inferior derecha de 11 mm de diámetro. Adenopatía pre vascular adyacente al arco aórtico de 11 mm. No observo focos de condensación pulmonar parenquimatosa. Banda parenquimatosa pulmonar de aspecto atelectásico a nivel del lóbulo medio. No observo derrame pleural. Aorta y arteria pulmonar de calibre normal. Reservorio de quimioterapia en pared torácica superior izquierda con extremo distal de catéter a nivel de la vena cava superior. No observo derrame pericárdico.
Impresión: Control de Ca testicular, presencia de nódulos pulmonares y adenopatías mediastínicas, la de mayor tamaño es cérvico - mediastínica yugular baja izquierda.